Informe de TC de tórax

Hallazgos:
Árbol tráqueo-bronquial principal permeable. Signos de hipoinsuflación pulmonar. Opacidades en vidrio esmerilado de distribución en parches, de predominio en ambos lóbulos inferiores y la língula. No se observa derrame pleural o neumotórax. Nódulo sólido subpleural de 5 mm en el segmento posterior del lóbulo superior derecho (imagen 67, serie 1). Nódulo sólido calcificado de 4 mm en el segmento lateral del lóbulo medio (imagen 93, serie 1). Grandes vasos mediastínicos de trayecto y calibre normal. La arteria pulmonar mide 28 mm. Ateromatosis calcificada del arco aórtico, vasos supra-aórticos y aorta descendente. Calcificaciones en el territorio coronario izquierdo. Catéter yugular derecho con extremo distal en vena cava superior. No se observan linfonodos mediastínicos aumentados de tamaño. Espondilosis dorsal. Cambios degenerativos en articulaciones costoesternales. Sonda enteral avanzada hasta estómago.

Impresión:
Atelectasias bilaterales. Aterosclerosis aórtica y coronaria.